Hallazgos: Árbol traqueo bronquial principal de calibre conservado y permeable. Existen pequeños focos de condensación bilaterales, con algunas zonas de vidrio esmerilado . Las de mayor tamaño se ubican en el vértice del lobulo superior derecho y en el segmento apicoposterior del lobulo superior izquierdo, este último con una pequeña cavitación de 8 mm que se asocia a condensaciones satélites periféricas y broncograma aéreo. Aorta torácica y troncos arteriales supraaórticos de calibre normal y permeable. Como variante anatómica se observa una tronco venoso braquiocefalico izquierdo aberrante (trayecto retroaortico).. Existe un defecto de llene en una rama segmentaria de la arteria pulmonar izquierda para el segmento basal posterior compatible con trombo. Corazón de tamaño normal, sin derrame pericárdico. No se identifican adenopatías mediastínicas.
Impresión: El patron radiológico no es característico de neumonia por P. jiroveci. Por la presencia de cavitación se sugiere considerar la posibilidad de TBC pulmonar o consolidación neumónica bacteriana . Tromboembolismo pulmonar de ramas segmentaria basal posterior izquierda, sin signos de sobrecarga ventricular.